Tomografía computada de tórax

Descripción de hallazgos:
Hipoinsuflación. Vía aérea principal permeable. Ha aparecido extenso vidrio esmerilado parcheado bilateral que compromete todos los lóbulos. Atelectasia parcial de língula y lóbulo inferior izquierdo. Derrame pleural laminar izquierdo. No se observa neumotórax. Acentuada dilatación del tronco arteria pulmonar, mide 39 mm. Las ramas lobares y segmentarias de la arteria pulmonar también están dilatadas y sufren amputación brusca hacia la periferia. Aorta con calcificaciones parietales. By-pass aorto aórtico. Coartación aórtica crítica conocida, con calcificaciones en el lumen de la aorta descendente. Corazón aumentado de tamaño. Calcificaciones en la pared de la aurícula izquierda. Prótesis valvular mitral. No se observa derrame pericárdico. Calcificaciones en arterias coronarias y troncos supraaórticos. Tejido con densidad partes blandas de márgenes bien delimitados fusiforme en el tejido adiposo epipericárdico izquierdo, levemente hiperdenso, mide aproximadamente 6,5 cm x 25 mm, con algunas calcificaciones y clips quirúrgicos, impronta suavemente el pericardio, sin invadirlo, posiblemente residual de un gran hematoma visto en 2013. Dilatación de los vasos mamarios internos. Fracturas con signos de consolidación en evolución del quinto, sexto y séptimo arco costales derechos, no desplazadas. Secuelas de fracturas costales anteriores izquierdas. Alambres de esternotomía continuos bien alineados. Electrodos epicárdicos.

Impresión:
Vidrio esmerilado parcheado bilateral, inespecífico, pudiera ser de origen inflamatorio o estar en contexto de transfusión reciente (TRALI). Atelectasia parcial basal izquierda. Derrame pleural laminar izquierdo. Signos de hipertensión pulmonar. Cardiomegalia. Ateromatosis aortocoronaria. Fracturas costales derechas con signos de consolidación en evolución. Resto sin cambios significativos.